Descripción de hallazgos: Tráquea y bronquios de calibre normal. Leve engrosamiento peribronquial difuso bilateral. Discretos nódulos peribroncovasculares en vidrio esmerilado en ambos lóbulos superiores, lóbulo medio y ambos lóbulos inferiores, de predominio en lóbulo inferior derecho de hasta 4mm. Foco de condensación pequeño en segmento basal posterior del lóbulo inferior ipsilateral. Vidrio esmerilado parcheado y leve engrosamiento intersticial interlobular en LID. No se identifican otras áreas de condensación. Retículo en lóbulo inferior derecho que corresponde a área de fibrosis focal. Leve derrame pleural derecho. Corazón de tamaño normal. Calcificación y probable stent en arterias coronarias. Arteria pulmonar de 32 mm, con una relación aorto-pulmonar 1:1. Calcificaciones en plano valvular aórtico y en anillo valvular mitral. Aorta de calibre normal, elongada, con múltiples placas de ateroma calcificadas en las paredes. Troncos vasculares supraaórticos elongados, con placas de ateroma calcificadas en las paredes. Adenopatía aislada periesofágica superior derecha de 10 mm. Se identifican otras adenopatías mediastínicas. Ascenso del fondo gástrico hacia el tórax, con caracteres de hernia paraesofágica. Pared del tórax sin lesiones. No se han agregado lesiones óseas destructivas. Importantes cambios degenerativos dorsolumbares.
Impresión: Engrosamiento bronquial, peribronquial y opacidades en vidrio esmerilado de predominio basal derecho que impresionan en el contexto de un compromiso inflamatorio-infeccioso. Derrame pleural marginal derecho. Hernia hiatal. Importante ateromatosis aortocoronaria.